TC DE TÓRAX
DESCRIPCIÓN DE HALLAZGOS: Árbol traqueobronquial principal permeable. No se observan focos de condensación ni nódulos pulmonares de aspecto sospechoso. Sin derrame pleural ni engrosamientos pleurales. Bandas atelectásicas subsegmentarias en el lóbulo medio, língula y base pulmonar izquierda. Grandes vasos mediastínicos de trayecto y calibre habitual. Corazón de tamaño normal, sin derrame pericárdico. Adenopatías paracardíacas derechas de hasta 7 mm, en la cadena mamaria interna izquierda de hasta 8 mm, paraaórticas bajas izquierdas de hasta 9 mm, y del ligamento pulmonar de hasta 10 mm, sin variación significativa respecto al estudio previo. Esqueleto óseo torácico sin lesiones de aspecto agresivo. Reservorio subcutáneo en pared torácica superior derecha derecho con extremo distal en unión cavo atrial.
IMPRESIÓN: Adenopatías intratorácicas sin cambios respecto a estudio previo.